Tomografía computada de tórax

Descripción de hallazgos:
Examen técnicamente adecuado, con buena opacificación de la arteria pulmonar y sus ramas. No se observan defectos de llene en el árbol arterial pulmonar compatibles con trombos. Tronco de la arteria pulmonar de 25 mm de diámetro. Cámaras cardiacas de tamaño conservado, con relación VD/VI < 1. Flap de disección de la aorta torácica con origen a nivel de la arteria subclavia izquierda, el cual se extiende a ambas arterias iliacas comunes. Presenta un calibre de diámetro maximo de 35mm en su segmento descendente, identificándose trombosis parcial del falso lumen. Se observa compromiso parcial del segmento más proximal de la arteria subclavia izquierda, la cual esta permeable hacia distal. El tronco celiaco, las arterias mesentérica superior, mesentérica inferior y renales tienen su origen el lumen verdadero y se observan permeables. Extensión del flap al ostium del tronco celíaco. No se observan linfonodos mediastínicos aumentados de tamaño. Superficies pleurales y pericardio sin alteraciones. Árbol traqueo-bronquial principal permeable. Atelectasias bi basales. No se observan imágenes de condensación ni nódulos mayores de 4 mm. Esqueleto torácico sin lesiones traumáticas ni infiltrativas evidentes. En forma incidental se observa dilatación de la vía biliar intra y extra hepática sin un factor obstructivo evidente. Hernia umbilical de contenido adiposo sin signos de complicación.

Impresión diagnóstica:
Examen sin evidencias de tromboembolismo pulmonar. Flap de disección de aorta toraco-abdominal con compromiso de ambas arterias iliacas, Stanford B.